Informe de TC de tórax

Antecedentes:
Neoplasia gástrica antral.

Hallazgos:
Vía aérea permeable. Banda cicatriciales y bronquiectasias en el segmento apicoposterior del lóbulo superior izquierdo. Algunos nódulos centrolobulillares en la língula y segmento posterior del lóbulo superior derecho. En el lóbulo segmento superior del lóbulo inferior izquierdo se observa una opacidad nodular alargada polilobulada, de 18 mm de diámetro mayor, con leve vidrio esmerilado adyacente, y que se relaciona con una banda cicatricial con una calcificación y pequeños nódulos. Leve reticulado subpleural bilateral inespecífico. Pleura normal. Aorta de trayecto y calibre conservado. Placas de ateroma en la pared aórtica. Arteria pulmonar de calibre normal. Corazón tamaño normal. Calcificación en el anillo valvular mitral. Leve derrame pericárdico. Cambios degenerativos de columna dorsal. Tendinopatía cálcica en el hombro izquierdo.

Impresión:
Cambios cicatriciales y bronquiectasias en el LSI. Signos inflamatorios de la vía aérea distal. Opacidad nodular alargada en el segmento superior del lóbulo inferior izquierdo que posiblemente corresponde a una lesión de origen inflamatorio, y que incluye la posibilidad de una TBC. Leve derrame pericárdico.